Informe de TC de tórax

Descripción de hallazgos:
Examen limitado parcialmente por artefacto de movimiento. Árbol traqueo-bronquial principal permeable. Algunas imágenes endotraqueal adheridas a la pared traqueal derecha, que podrían corresponder a impactaciones mucosas. No se observa imágenes de condensación ni nódulos. Fino retículo bibasal inespecífico, que puede estar en contexto hipoinsuflatorio. Bandas atelectásicas bilaterales y disminución del volumen global en ambos lóbulos inferiores. No se observa derrame pleural. Corazón de tamaño normal. No se identifica derrame pericárdico. Calcificaciones en la válvula aórtica. Grandes vasos mediastínicos de calibre y trayecto conservados. Ateromatosis calcificada aórtica, de vasos coronarios y de la válvula mitral. Pequeña vena cava izquierda persistente como variante. No se observa linfonodos mediastínicos aumentados de tamaño. Esqueleto torácico sin lesiones traumáticas sin infiltrativas. Aumento de cifosis dorsal.

Impresión:
Banda atelectásicas basales Ateromatosis calcificada aórtica y de vasos coronarios.